Tomografía computada de tórax

Descripción de hallazgos:
En el territorio vascular pulmonar no se observan defectos de llene que sugieran tromboembolismo. El tronco de la arteria pulmonar principal mide 36 mm. Aumento de tamaño de las cavidades cardiacas derecha con relación VD - VI mayor de 1. Aumento de calibre de la vena cava superior e inferior con reflujo de contraste en la vena cava inferior. Arterosclerosis aórtica. No se observa dilatación de arterias bronquiales. Linfonodos mediastínicos sin alteraciones. Tráquea y bronquios permeables, de calibre conservado. No se observan focos de condensación ni nódulos pulmonares. Bronquiectasias aisladas en el segmento lateral del lóbulo medio. Superficies pleurales normales.

Impresión diagnóstica:
Examen sin hallazgos sugerentes de tromboembolismo pulmonar. Signos de hipertensión pulmonar. Bronquiectasias aisladas en el lóbulo medio. Arterosclerosis aórtica.